Descripción de hallazgos:
Árbol traqueo bronquial principal permeable. Tubo traqueal bien posicionado. En el parénquima pulmonar persisten patrón micronodular difuso de aspecto miliar, se han agregado múltiples focos de relleno alveolar, de distribución en parches. Respecto a examen previo, llama la atención la presencia de derrame pleural bilateral, que determina, condensación atelectásica pasiva de segmentos basales de ambos lóbulos inferiores. En el mediastino persisten extensas adenopatías confluentes, que en el actual control presentan mayor grado de necrosis, y discreto mayor volumen que en control previo. Aorta y arteria pulmonar permeables. Corazón de tamaño normal. Derrame pericárdico laminar. No observo neumotórax. Sonda enteral con su extremo distal a nivel del estómago. Vía venosa subclavia derecha con extremo distal en vena cava superior. No observo alteraciones óseas significativas. En la región cervical izquierda se advierte cambios post quirúrgicos, y una imagen de catéter de drenaje con su extremo distal a nivel del compartimento carotídeo.

Impresión diagnóstica:
Extenso compromiso pulmonar, de patrón miliar, asociado a focos de relleno alveolar, los cuales han aumentado respecto a control previo. Se ha agregado derrame pleural derecho y ha aumentado el derrame pleural izquierdo, determinando condensación atelectásica de lóbulos inferiores. Aumento de volumen y mayor grado de necrosis de adenopatías mediastínicas. Cambios post quirúrgicos en la región cervical. No se observa neumotórax.